Informe de TC de tórax

Descripción de hallazgos:
Persisten los múltiples defectos de llene de las ramas segmentarias de la arteria pulmonar en forma bilateral, los que ahora presentan similar extensión y son levemente menos definidos. Corazón de tamaño aumentado con crecimiento auricular izquierdo, con relación VD/VI < 1. Se identifica una dilatación sacular del cayado de la vena ácigos de hasta 17mm. Grandes vasos mediastínicos de trayecto y calibre conservados. El tronco de la arteria pulmonar mide 25 mm, sin variaciones. Árbol traqueo-bronquial principal permeable. Abundantes secreciones densas dentro del lumen traqueal y bronquios fuente, identificando extravasación del medio de contraste en fase venosa posterior al tubo endotraqueal.. Ha disminuido el derrame pleural bilateral, actualmente de leve cuantía y mayor a derecha, con reexpansión parcial de los lóbulos inferiores y del segmento lateral del lóbulo medio, persistiendo los focos de condensación descritos previamente, los que se asocian a extenso vidrio esmerilado y engrosamiento septal liso de predominio en lóbulos inferiores. Pericardio sin alteraciones. No se observan linfonodos mediastínicos aumentados de tamaño. Esqueleto torácico sin lesiones traumáticas ni destructivas. Tubo traqueal a 1 cm de la carina. Catéter venoso central sin cambios de posición. Sonda enteral avanzada al fondo gástrico.

Impresión diagnóstica:
Abundantes secreciones densas traqueobronquiales con presencia de medio de contraste intraluminal en fase venosa por detrás del extremo distal del tubo endotraqueal lo que sugiere sangrado activo a este nivel. Disminución del derrame pleural bilateral, actualmente de leve cuantía. Persistencia de los focos de condensación en el lóbulo medio y ambos lóbulos inferiores compatibles con áreas de infarto pulmonar, asociados a extenso vidrio esmerilado que pueden estar en contexto de hemorragia alveolar o tener un origen inflamatorio. Imagen sugerente de dilatación aneurismática del cayado de la vena ácigos. Cardiomegalia. Resto sin variaciones significativas.